TC de tórax

Hallazgos:
Vía aérea central permeable. Moderado enfisema centrolobulillar y paraseptal, de distribución heterogénea, con mayor compromiso de los lóbulos superiores. Densidades reticulares periféricas asociadas a bronquiolectasias por tracción, con compromiso predominante de las bases. No se observa panal. No se observa variación con respecto a examen previo. No se observa foco de condensación. Corazón levemente de tamaño. Abundante calcificaciones coronarias. Puentes aortocoronarios. Tronco de la arteria pulmonar de calibre normal. No se observa linfonodos mediastínicos aumentados de tamaño.

Impresión diagnóstica:
Enfisema pulmonar y enfermedad pulmonar difusa fibrosante, estable con respecto a examen previo.